TC de tórax

Hallazgos:
Colección pleural basal postero-medial a izquierda con aumento de grosor y realce de las hojas pleurales. Se observa otro pequeño lóculo pleural en el borde lateral del hemitórax izquierdo. Foco de condensación en segmentos basales del lóbulo inferior izquierdo asociados al derrame. También se observa una banda atelectasia en el segmento medial del lóbulo medio y segmento basal posterior del lóbulo inferior derecho. En mediastino se observa como variante anatómico una vena cava superior izquierda persistente. No se observa linfonodos mediastínicos aumentados de tamaño. Cámaras cardíacas de tamaño normal. No se observa derrame pericárdico Dilatación del esófago con aumento de de grosor de sus paredes en el extremo distal, lo que se sugiere estudiar en forma dirigida.